Tomografía computada de tórax
Hallazgos: Arbol traqueobronquial principal permeable. En el segmento apical del lóbulo superior derecho se observa un nódulo mixto no calcificado de aproximadamente 5 mm de diámetro. No observo otros nódulos pulmonares, ni signos de enfermedad pulmonar intersticial. En mediastino no se observan adenopatías. Corazón y grandes vasos mediastínicos de calibre y trayecto conservado. No hay derrame pleural ni pericárdico.
Impresión: Nódulo pulmonar del lóbulo superior derecho.